HALLAZGOS:
Examen técnicamente adecuado, con buena opacificación de la arteria pulmonar y sus ramas. No se observan defectos de llene en el árbol arterial pulmonar compatibles con trombos. Tronco de la arteria pulmonar de 21 mm de diámetro. Cámaras cardiacas de tamaño conservado, con relación VD/VI < 1. Catéter venoso central subclavio derecho con extremo distal vena cava superior Grandes vasos mediastínicos sin alteraciones. No se observan linfonodos mediastínicos aumentados de tamaño. No se observa derrame pericárdico. Leve derrame pleural izquierdo Árbol traqueo-bronquial principal permeable. Pulmones adecuadamente insuflados, sin imágenes de condensación ni nódulos. Hígado de normal densidad, disminuido de tamaño, con aumento relativo del tamaño del lóbulo izquierdo y del caudado, de contornos nodulares. No se observan lesiones focales. Vesícula biliar normalmente distendida, con pared de aspecto engrosado y al menos cinco cálculos cálcicos en su interior. No se visualiza el bazo; se observan Coils en el lecho esplénico y una imagen de 3 x 1cm, sugerente de una colecci{on residual. Estomago moderadamente distendido con elementos densos en la pared anterior y posterior del fondo además de periesofagicos. Liquido ascítico peri hepatico

IMPRESIÓN DIAGNÓSTICA:
Examen sin evidencias de tromboembolismo pulmonar.